Tomografía computada de tórax
Descripción de hallazgos: Tráquea y bronquios principales permeables. Divertículo traqueal posterolateral derecho de 12 mm, no complicado. No han aparecido nódulos pulmonares. Tampoco se observa condensaciones. Resolución del derrame pleural izquierdo. Corazón de tamaño normal. Pericardio fino. Aorta torácica de calibre normal, con placas de ateroma calcificadas. Tronco pulmonar mide 25 mm de diámetro. Los defectos de llenado de ramas segmentarias y subsegmentarias de la arteria pulmonar derecha del estudio previo no son visibles actualmente, en este examen no angiográfico. No se observan linfonodos mayores de 10 mm. Esqueleto tóracico sin lesiones traumáticas ni destructivas. Dos nódulos mamarios con calcificación periférica del cuadrante superointerno derecho, sin cambios. Catéter reservorio de quimioterapia infraclavicular derecho, con extremo en unión cavo atrial. Glándula tiroides pequeña, con pequeños nódulos hipodensos. Pequeña hernia hiatal por deslizamiento.
Impresión: Resolución del derrame pleural izquierdo y de las imágenes de tromboembolismo pulmonar derechas. Resto del estudio sin cambios significativos.